TC de tórax
Hallazgos: Vía aérea principal permeable. No se observa focos de condensación ni nódulos pulmonares sospechosos. Persiste compromiso intersticial difuso caracterizado opacidades reticulares de distribución periférica y predominio basal, asociadas a bronquiectasias y bronquiolectasias por tracción, sin panalización. Ha disminuido significativamente el vidrio esmerilado periférico de los lóbulos superiores, persistiendo sin variaciones de cuantía y extensión el compromiso fibrótico pulmonar ante descrito. No se observa derrame pleural. Aumento de calibre del tronco arteria pulmonar hasta 32 mm. Calcificaciones parietales aórticas en arterias coronarias. Cámaras cardíacas de tamaño normal. Ha desaparecido el derrame pericárdico. Linfonodos mediastínicos de tamaño normal. Esófago distendido, con contenido alimentario, posiblemente en contexto de enfermedad de base. Esqueleto torácico sin lesiones infiltrativas.
Impresión: Enfermedad difusa con fibrosis, con estabilidad de compromiso fibrótico y disminución significativa del vidrio esmerilado de los lóbulos superiores. Aumento de calibre de la arteria pulmonar, sugerente de hipertensión pulmonar. Ateromatosis aortocoronaria.